Tomografía computada de tórax
Hallazgos: Se obtiene adecuada opacificación de arteria pulmonar y sus ramas. Tronco de arteria pulmonar de calibre normal, mide 2,7 cm. No se observan defectos de llene sugerentes de trombos. Relación ventrículo derecho/ventrículo izquierdo menor a uno. Arbol traqueobronquial principal permeable. Pulmones adecuadamente insuflados. No se observan signos de neumotórax ni condensaciones. No se observa derrame pleural. No se identifican linfonodos mediastínicos aumentados de tamaño. Corazón de tamaño normal.
Impresión: Examen negativo para tromboembolismo pulmonar.